TC de tórax

Descripción de hallazgos:
Adecuada opacificación del tronco de la arteria pulmonar. Tronco pulmonar de calibre normal (10 mm). No se observan defectos de opacificación de arterias pulmonares principales o segmentarias. Corazón aumentado de tamaño, con hipertrofia ventricular izquierda concéntrica. Relación VD/VI < 1. No se observa derrame pericardico. Ateromatosis calcica del arco áortico y aorta descendente, que se extiende a ramas supra-aórticas, con estenosis de alrededor de 50% del tronco braquiocefalico derecho. Grandes vasos mediastínicos de trayecto normal. Incipientes calcificaciones valvulares aórticas. Árbol tráqueo-bronquial principal permeable. Leves fenómenos hipoventilatorios basales bilaterales. Pulmones sin sombras de condensación ni nódulos. No se observa derrame pleural ni neumotorax. No se observa linfonodos mediastínicos aumentados de tamaño. Pequeñas lesiones focales tiroideas izquierdas, inespecíficas. Pequeños granulomas calcificados hepáticos y esplénicos de aspecto secuelar.

Impresión:
Examen sin evidencias de TEP. Corazon de tamaño en limite normal alto. Ateromatosis calcica aortica. Pequeñas lesiones focales tiroideas izquierdas, inespecíficas. Pueden ser mejor caracterizadas con ecografia.